Tomografía computada de tórax

Antecedentes: Enfisema. Árbol traqueo-bronquial principal permeable. Leve engrosamiento bronquial difuso. No se observa enfisema. Pequeño traqueocele derecho. Pequeños granulomas calcificados de hasta 3 mm en segmento superior del LID y segmento basal posterior del LII. Nódulo de 3 mm paracisural izquierdo compatible con linfonodo. No se observan nódulos sospechosos. Engrosamiento pleuroparenquimatoso apical bilateral mayor a derecha. Restantes superficies pleurales y pericardio sin alteraciones. Corazón de tamaño normal. Escasas calcificaciones parietales en raíz aórtica. Grandes vasos mediastínicos de trayecto y calibre normal. Placas calcificadas en arco aórtico, arterias subclavia izquierda y braquiocefálica derecha. No se observan linfonodos mediastínicos ni hiliares mayores de 10 mm.

Impresión:
Leve engrosamiento parietal bronquial. Ateromatosis calcica aórtica y de algunos vasos supraaórticos.